Informe de TC de tórax
Hallazgos: Árbol tráqueo-bronquial principal permeable. Grandes vasos mediastínicos de trayecto y calibre normal. Pulmones bien insuflados, sin sombras de condensación ni nódulos. Quiste de 8 mm con contenido aereo en el segmento basal posterior del lobulo inferior izquierdo. Imagen lineal de aspecto residual en el vértice del lobulo superior izquierdo. No se observa derrame pleural. No se observa linfonodos hiliares ni mediastínicos aumentados de tamaño. Cámaras cardíacas de tamaño normal. Escoliosis dorsal levoconvexa.
Impresión: Sin evidencias de compromiso pulmonar o mediastínico.